Tomografía computada de tórax
Hallazgos: Tráquea y bronquios permeables, de calibre conservado. Parénquima pulmonar de estructura normal, sin focos de condensación ni nódulos sospechosos. Opacidades lineales basales que pueden corresponder a un hallazgo normal para la edad de la paciente. Pequeños quistes enfisematosos bilaterales. Bronquiectasia aislada en el lóbulo inferior izquierdo. No se observa derrame pleural. Grandes vasos del mediastino de trayecto y calibre conservado. Ateroesclerosis aórtica. Corazón de tamaño normal. En el mediastino anterior, adyacente a la aorta ascendente se observa un nódulo sólido redondeado, bien delimitado de 12 mm de diámetro, homogéneo, con densidad en rango sólido. No se observan adenopatías hiliares, cervicales o axilares. Glándula tiroides de estructura heterogénea con nódulos mal definidos en su espesor. Cambios degenerativos de columna dorsal.
Impresión: Nódulo sólido del mediastino anterior que plantea el diagnóstico diferencial entre una adenopatía y un timoma.